INFORME DE TC DE TÓRAX

HALLAZGOS:
Catéter de quimioterapia subclavio izquierdo con su extremo distal en vena cava superior. Árbol traqueobronquial principal de calibre conservado y permeable. La masa ubicada en el lóbulo inferior derecho se observa de similar tamaño y características que en estudio previo, actualmente mide 40 x 17 mm . No se identifica la aparición de nuevos nódulos pulmonares. No se observa derrame pleural ni neumotórax. Aorta torácica, arteria pulmonar y troncos arteriales supraaórticos de calibre normales. Pequeña calcificación parietal del arco aórtico. Corazón de tamaño normal, sin derrame pericárdico. No se observan adenopatías mediastínicas.

IMPRESIÓN:
Control de neoplasia pulmonar sin variaciones significativas respecto a estudio previo. Ateromatosis cálcica aórtica.